Informe de TC de tórax

Hallazgos:
Árbol tráqueo-bronquial principal permeable. Grandes vasos mediastínicos de trayecto y calibre normal. Placas ateromatosas calcificadas en aorta y arterias coronarias. Pulmones bien insuflados, sin imágenes de condensación. Nódulo sólido de 8mm en el segmento superior del lóbulo inferior izquierdo. Nódulo calcificado de 4mm en el segmento posterior basal del lóbulo inferior derecho, sin cambios. No se observa derrame pleural. No se observa linfonodos mediastínicos aumentados de tamaño. Corazón de tamaño normal. Bocio multinodular.

Impresión:
Nódulo pulmonar sin cambios. Bocio multinodular sin cambios. Ateromatosis cálcica de la aorta y arterias coronarias.